Hallazgos: Tráquea y árbol bronquial principal permeables, con algunas secreciones que se movilizan con la tos. Bronquiectasias por tracción en el lóbulo medio. Engrosamiento del intersticio peribroncovascular axial. Engrosamiento septal interlobulillar, asociado a áreas de atenuación en vidrio esmerilado, compatibles con patrón de “crazy paving”, con predominio en lóbulos superiores y distribución centroaxial. Ha aumentado el enfisema paraseptal, haciéndose evidentes algunas bulas en el lóbulo inferior izquierdo y lóbulo medio. No se observan nódulos sospechosos. Leve derrame pleural bilateral, de mayor cuantía a derecha. No se identifica neumotórax. Corazón de tamaño normal, con calcificaciones coronarias y del plano valvular aórtico. No se identifica derrame pericárdico. Grandes vasos mediastínicos de calibre y trayecto conservado. Ateromatosis del arco aórtico, vasos supraaórticos, aorta ascendente y descendente. Adenopatías mediastínicas, la mayor a nivel paratraqueal inferior derecho de 16 mm y de hasta 18 mm en el hilio derecho, algunas de ellas con calcificaciones. Leve dilatación del esófago torácico. Nódulos tiroideos. Suturas de esternotomía continuas. Cambios degenerativos de la columna dorsolumbar, no se observan lesiones óseas de aspecto agresivo.
Impresión: Enfisema paraseptal, asociado a bulas, levemente mayores que en estudio previo. Engrosamiento peribroncovascular y septal asociado a opacidades en vidrio esmerilado, de carácter inespecífico. Leve derrame pleural bilateral, mayor a derecha. Calcificaciones aorto-coronarias, supraaórtica y del plano valvular aórtico. Adenopatías mediastínicas e hiliares.